Tomografía computada de tórax
Hallazgos: Árbol traqueo-bronquial principal permeable. Pulmones adecuadamente insuflados, sin imágenes de condensación. Nódulo en vidrio esmerilado de hasta 13 mm en el lóbulo superior derecho (imagen 58 de la serie 1), de aspecto indeterminado. Superficies pleurales y pericardio sin alteraciones. Corazón de tamaño normal. Grandes vasos mediastínicos de trayecto y calibre normales. No se observan linfonodos mediastínicos aumentados de tamaño. Esqueleto torácico sin lesiones traumáticas ni destructivas evidentes.
Impresión: Nódulo sub-sólido del lóbulo superior derecho, indeterminado. Se sugiere controlar en 6 a 8 semanas.